TOMOGRAFÍA COMPUTADA DE TÓRAX
HALLAZGOS: Árbol tráqueo-bronquial principal permeable. Tubo traqueal bien posicionado. Grandes vasos mediastínicos de trayecto y calibre normal. Focos de condensación bibasales asociado a disminución de volumen de ambos lóbulos inferiores. Bandas atelectásicas lingulares. Leve derrame pleural bilateral. No se observa linfonodos mediastínicos aumentados de tamaño. Corazón de tamaño normal. Vía venosa central yugular derecha con extremo distal en aurícula derecha. Defecto de realce de la vena yugular interna derecha proximal al cateter. Dos sondas enterales con extremos distales en abdomen.
IMPRESIÓN DIAGNÓSTICA: Focos de condensación-atelectasias en ambos lóbulos inferiores. Leve derrame pleural bilateral. Imagen endoluminal en vena yugular interna derecha, puede corresponder a artefacto de flujo o trombo, caracterizar con ultrasonido.